Hallazgos: Vía aérea principal permeable. Pequeño traqueocele posterolateral derecho. Los pequeños nódulos pulmonares bilaterales no presentan cambios, el mayor de 5 mm paracisural en LM (imagen 128). No se identifica derrame pleural ni pericárdico. Corazón de tamaño normal. Grandes vasos mediastínicos de calibre normal. Falta de representación de la vena yugular izquierda, hallazgo presente desde TC del 30/05/2018. Adenopatía paraesofágica inferior derecha de 10 mm. Nodulo de 18 mm posterior al lobulo tiroideo derecho, paraesofágico, sin cambios. Acuñamiento anterior y hundimiento de la plataforma superior del cuerpo vertebral T12, sin cambios. Leve dilatación esofágica, con contenido líquido aéreo, hernia hiatal por deslizamiento y varices periesofágicas.
Impresión: Pequeños nódulos pulmonares bilaterales, sin cambios. Adenopatía paraesofágica. Nodulo retrotiroideo paraesofágico, sin cambios.